TC de tórax
Descripción de hallazgos: Árbol traqueo-bronquial principal permeable. Bronquiectasia aislada con contenido aéreo en el segmento apical del lóbulo superior derecho. Pulmones sin imágenes de condensación. El nódulo sólido de 3 mm en el segmento basal anteromedial del lóbulo inferior izquierdo no presenta variaciones (imagen 223). No han aparecido otros nódulos. Algunas tenues opacidades en vidrio esmerilado mal definidas periféricas en los segmentos posteriores de ambos lóbulos inferiores. Superficies pleurales y pericardio sin alteraciones. No se observa derrame pleural. Corazón de tamaño normal. Grandes vasos mediastínicos de trayecto y calibre normales. No se observan linfonodos mediastínicos aumentados de tamaño. Ya no se identifica las adenopatías axilares descritas en estudio previo. Esqueleto torácico sin lesiones destructivas ni infiltrativas evidentes.
Impresión diagnóstica: Tenues opacidades en vidrio esmerilado periféricas en ambos lóbulos inferiores, que pueden tener un origen inflamatorio-infeccioso. Nódulo pulmonar izquierdo estable. Resto del examen sin variaciones significativas.